Informe de TC de tórax

Hallazgos:
Árbol traqueo-bronquial principal permeable. Escaso enfisema paraseptal y centrolobulillar bilateral. Pequeños focos de relleno alveolar y vidrio esmerilado en lóbulos superiores. Condensaciones en ambos lóbulos inferiores, mayor a derecha. No se observa derrame pleural ni neumotórax. Grandes vasos mediastínicos de trayecto y calibre normales. Calcificaciones parietales en arco aórtico. Corazón de tamaño normal. Pericardio sin alteraciones. Linfonodos mediastínicos e hiliares aumentados en número y tamaño, el mayor de ellos hiliar derecho de 13mm. Nódulo tiroideo izquierdo, hipodenso, de 8mm de diámetro. Tubo endotraqueal a 42mm de la carina. Sonda enteral avanzada infradiafragmática. Catéter venoso central derecho con extremo distal en vena cava superior. Esqueleto torácico sin lesiones traumáticas ni infiltrativas evidentes.

Impresión:
Condensaciones bilaterales según lo descrito, dado la localización podrían corresponder a neumonía aspirativa. Linfonodos hiliares y mediastínicos aumentados de tamaño. Escaso enfisema pulmonar. Ateromatosis aortica.